INFORME DE TC DE TÓRAX

HALLAZGOS:
Examen con adecuada opacificación de la arteria pulmonar y sus ramas, sin identificar defectos de llene compatibles con trombos. Grandes vasos mediastínicos de calibre normal, permeables. El tronco de la arteria pulmonar mide 22 mm. Ateromatosis aórtica y en subclavia izquierda. Corazón de tamaño normal, con relación VD/VI menor a 1. No se observa derrame pleural ni pericárdico. No se identifican linfonodos mediastínicos ni hiliares mayores de 10 mm. Vía aérea principal permeable. Focos de condensación y en vidrio esmerilado, algunos de morfología redondeada, ubicados en todos los segmentos pulmonares, de distribución predominante periférica y otros peribroncovasculares en menor cuantía. Existe mayor compromiso del aspecto posterior de ambos campos pulmonares y hacia los lóbulos inferiores. Opacidades pleuroparenquimatosas apicales derechas, inespecíficas. No se observan lesiones óseas de aspecto agresivo. Cambios degenerativos de la columna dorsal. Hernia hiatal pequeña. Tiroides levemente aumentada tamaño. Hígado de forma y densidad normales, con discreta hipertrofia del caudado. Presenta una lesión hipodensa de 5 mm en los segmentos IVa-b y otra de aspecto quístico de 13 mm en el segmento VI. Nefrolitiasis izquierda en los cálices medios de 2 mm, no obstructiva.

IMPRESIÓN DIAGNÓSTICA:
Examen sin evidencia de tromboembolismo pulmonar. Neumonía multifocal, con patrón altamente sugerente de COVID-19. Ateromatosis aórtica. Dos lesiones focales hepáticas hipodensas inespecíficas, pueden corresponder a quistes. Nefrolitiasis izquierda no obstructiva.